DESCRIPCIÓN DE HALLAZGOS:
Examen técnicamente adecuado, con buena opacificación de la arteria pulmonar y sus ramas. No se observa defectos de llenado sugerentes de trombos. Tronco de la arteria pulmonar mide 28 mm. Grandes vasos de trayecto y calibre normal. Placas de ateroma mixtas en aorta y origen de troncos supraaórticos. Cámaras cardíacas de tamaño conservado, con relación VD/VI < a 1. Adelgazamiento del miocardio a nivel apical del VI. No se observa derrame pericárdico. Calcificaciones coronarias. Leve derrame pleural bilateral, de discreta mayor cuantía. Adenopatía hiliar derecha de 11 mm, de similar tamaño. Cánula de traqueostomía bien posicionada. Vía aérea central permeable. Persistes las opacidades en vidrio esmerilado de predominio perihiliar y en el aspecto declive de lóbulos superiores e inferiores, asociados a focos de condensación periféricos, mayor en LID. Se han agregado engrosamiento liso de los septos en lóbulos inferiores y língula. Leve enfisema pulmonar estable. Catéter epicutáneo izquierdo con extremo distal en vena cava superior. Sonda enteral con extremo distal en estómago. Nódulos tiroideos derechos sin cambios. No se observa lesiones óseas de aspecto agresivo.

IMPRESIÓN:
Sin evidencia de tromboembolismo pulmonar. Se han agregado signos de congestión pulmonar asociados a leve derrame pleural bilateral, de discreta mayor cuantía. Adelgazamiento miocárdico del ápex posiblemente secuelar a infarto. Resto sin cambios significativos que consignar.